Tomografía computada de tórax

Descripción de hallazgos:
Árbol traqueo bronquial principal permeable. Leve dilatación bronquiolar con impactaciones mucosas distales en el segmento anterior del lóbulo superior derecho, asociadas a algunas densidades nodulares centrolobulillares, que no han variado. Se han resuelto los focos de condensación del lóbulo superior derecho, descritos en estudio previo, quedando su lugar algunas bandas parenquimatosas retráctiles de aspecto residual. Nódulo pulmonar del segmento posterior del lóbulo superior derecho de 5 mm (imagen 87), sin cambios significativos. Leve aumento de tamaño un nódulo sólido de 3 mm del segmento apicoposterior de lóbulo superior izquierdo (95) que previamente medía 2 mm. Trazas de enfisema centrolobulillar y paraseptal. No se observa derrame pleural ni neumotórax. Grandes vasos mediastínicos de trayecto y calibre normal. Corazón de tamaño normal. Adenopatía hiliar derecha de 10 mm, sin cambios con respecto a estudio previo. Nódulos hipodensos bilaterales en glándula tiroidea. No se observa lesiones traumáticas ni infiltrativas en esqueleto torácico. Espondilosis en columna dorsal.

Impresión:
Resolución de los focos de condensación del lóbulo superior derecho. Adenopatía hiliar derecha, sin cambios. Leve aumento de tamaño de un nódulo del lóbulo superior izquierdo y estabilidad del nódulo del lóbulo superior derecho. Signos inflamatorios de la vía aérea pequeña en el lóbulo superior derecho. Enfisema pulmonar. Nódulos tiroideos bilaterales.